INFORME DE TC DE TÓRAX

HALLAZGOS:
Árbol traqueo-bronquial principal permeable. Pulmones bien insuflados. En el segmento basal lateral y basal posterior derechos se identifican opacidades en vidrio esmerilado bien definidas con un pequeño foco de condensación que dado el contexto impresiona corresponder a un foco de contusión pulmonar, con un pequeño neumatocele traúmatico. No se identifican nódulos pulmonares sospechosos. Mínimo neumotórax basal derecho. Superficies pleurales y pericárdicas sin alteraciones. Corazón de tamaño normal, con relación VD/VI menor a 1. Tronco de arteria pulmonar mide 17 mm. No se identifican defectos de llene en el árbol arterial pulmonar compatibles con tromboembolismo pulmonar. Aorta y vasos supraaórticos sin alteraciones. No se identifican adenopatías mediastínicas ni hiliares. Fractura lineal no desplazada de aspecto agudo del arco posterior de la décima y onceava costilla derechas. Fracturas lineales de aspecto agudo en el tercio medio proximal y distal de la clavícula derecha minimamente desplazadas hasta 2 mm.

IMPRESIÓN DIAGNÓSTICA:
Foco de contusión pulmonar basal y mínimo neumotórax basal derechos. Fracturas costales derechas de aspecto agudo. Fractura clavicular derecha de aspecto agudo, según lo descrito.